Hallazgos: Árbol traqueo-bronquial principal permeable. Persiste el patrón reticular bilateral descrito en estudios anteriores. El foco de condensación derecho de meses sin cambios significativos. Han aparecido opacidades de relleno alveolar en los segmentos basales del LII y la región posterior del hemitórax derecho, periféricos, asociado a bandas atelectásicas. No se observa derrame pleural, ni neumotórax Corazón de leve mayor tamaño con respecto a examen previo. Aorta ascendente mide 36 mm en el eje axial (previo 33mm) y tronco arterial pulmonar 30 mm (previo 26 mm) No se observan adenopatías mediastínicas e hiliares.
Impresión: Foco de condensación derecho sin variaciones significativas. Focos de condensación bilaterales de predominio basal que no estaban presentes previamente. Resto del estudio sin variaciones.